TC de tórax

Hallazgos:
Tráquea y bronquios permeables y de calibre conservado. En el lóbulo inferior derecho se observa un tenue aumento de densidad en vidrio esmerilado del parénquima asociado a engrosamiento bronquiales y algunas opacidades nodulares centrolobulillares que sugieren un compromiso inflamatorio-infeccioso a este nivel. No se observan nódulos pulmonares. La aorta ascendente mide 35 mm y la descendente 25 mm. El tronco de la arteria pulmonar principal mide 28 mm. Placa de ateroma calcificada en aorta y arterias coronarias. Corazón levemente aumentado de tamaño . Pericardio normal. Linfonodos mediastínicos sin alteración.

Impresión diagnóstica:
Hallazgos sugerentes de leve compromiso inflamatorio-infeccioso en el lóbulo inferior derecho. Aterioesclerosis aórtica y de arterias coronarias. Cardiomegalia leve.